Informe de TC de tórax

Hallazgos:
Tráquea y bronquios permeables, de calibre conservado. En el parénquima se observan cinco pequeños nódulos pulmonares, el mayor de ellos se ubica en la región basal posterior derecha mide 4 mm. No se observan focos de condensación ni derrame pleural. Grandes vasos de trayecto y calibre conservado. Placa de ateroma calcificada en la pared aórtica y en arterias coronarias. Corazón de tamaño normal. Pericardio sin alteraciones. Linfonodos hiliares y mediastínicos normales.

Impresión:
Pequeños nódulos pulmonares de naturaleza indeterminada. Ateroesclerosis aórtica y de arterias coronarias.